TOMOGRAFÍA COMPUTADA DE TÓRAX

DESCRIPCIÓN DE HALLAZGOS:
Se obtiene contraste adecuado de la arteria pulmonar y sus ramas. El tronco de la arteria pulmonar se observa dilatado, mide 3.5 cm. a nivel de la bifurcación. No se observa efecto de llene sugerente de trombo. No se observa dilatación de las arterias bronquiales. Moderado derrame pleural a izquierda. Aumento de grosor del intersticio axial peribronco vascular en ambos pulmones ¿congestión pulmonar secundario a falla cardíaca?. No se observa aumento de grosor septal. Cámaras cardíacas aumentadas de tamaño. Relación ventrículo derecho ventrículo izquierdo menor a 1. Nódulo de 9 mm. de diámetro en el plano de la cisura mayor.

IMPRESIÓN:
Examen negativo para trombo-embolismo pulmonar. Derrame pleural izqueirdo. Probable congestión pulmonar secundario a falla cardíaca. Nódulo pulmonar de naturaleza indeterminada en el pulmón derecho